Tomografía computada de tórax

Hallazgos:
Árbol tráqueo-bronquial principal permeable. Grandes vasos mediastínicos de calibre normal. Pulmones bien insuflados, sin imágenes de condensación. No se observan nódulos mayores de 3 mm. Banda atelectásica base pulmonar izquierda. No se observa derrame pleural. No se observa linfonodos mediastínicos aumentados de tamaño. Linfonodos retrocrural e hiliar a derecha de 6 mm. Corazón de tamaño normal. No se observa derrame pericárdico.

Impresión:
Banda atelectásica base pulmonar izquierda.